Tomografía computada de tórax

Hallazgos:
Árbol traqueo-bronquial principal permeable. Bronquios con paredes engrosadas en forma difusa y algunos tapones mucosos distales. Enfisema moderado centrolobulillar y paraseptal leve, de predominio en lóbulos superiores. Nódulo de 5 mm de diámetro en segmento apical de lóbulo superior derecho (imagen 69). Micronódulos centrolobulillares en vidrio esmerilado periféricos en los lóbulos superiores, sugerente de bronquiolitis respiratoria en relación con hábito tabáquico. Patrón de atenuación en mosaico pulmonar bilateral, con algunas zonas hipodensas con disminución de calibre de los vasos. Corazón de tamaño normal. Calcificaciones en arterias coronarias. Grandes vasos mediastínicos de trayecto conservados. Tronco arteria pulmonar de 30 mm de diámetro. No se observa linfonodos mediastínicos mayores a 10 mm. Linfonodos calcificados axilares izquierdos. No se observa lesiones traumáticas ni infiltrativas en esqueleto torácico. En cuerpo vertebral de T9 se observa foco de enostosis. Hígado con prominencia del lóbulo izquierdo y del lóbulo caudado, pudiera ser manifestación de daño hepático crónico.

Impresión:
Enfisema pulmonar moderado. Pequeño nódulo pulmonar apical derecho de naturaleza indeterminada. Ateromatosis aortocoronaria.